Informe de TC de tórax

Hallazgos:
Vía aérea principal permeable. No se observa focos de condensación ni nódulos de carácter sospechoso. Leve aumento difuso de tamaño la glándula tiroides. Grandes vasos mediastínicos permeables y de calibre normal. Corazón normal. No se observa derrame pericárdico. Tampoco derrame pleural ni nódulos pleurales. Linfonodo prevascular izquierdo con centro hipodenso de 11 mm de diámetro menor. Secuela de fractura del segundo arco costal anterior izquierdo. Sin lesiones óseas de carácter agresivo.

Impresión:
Bocio leve. Pequeña adenopatía prevascular izquierda.